HALLAZGOS: Tráquea y bronquios de calibre normal, permeables. Placas pleurales calcificadas en los segmentos anteriores de los lóbulos superiores. No se observa derrame pleural. Dos pequeñas calcificaciones subpleurales en la base derecha y en el segmento superior del lóbulo inferior izquierdo. No se identifican áreas de condensación ni nódulos pulmonares de carácter sospechoso. Corazón de tamaño normal. Arteria pulmonar de calibre conservado. Aorta de calibre normal, con placas de ateroma predominantemente hipodensas. No se identifica adenopatías en mediastino. No se identifica lesiones óseas destructivas. Hemangioma en cuerpo vertebral de T5.
IMPRESIÓN: Placas pleurales calcificadas bilaterales. Ateromatosis aórtica.